TC de tórax
Hallazgos: Árbol traqueobronquial principal permeable. No se observa condensaciones ni nódulos pulmonares mayores de 5 mm. Pequeño nódulo de 3 mm en el segmento posterior del lóbulo superior derecho, sin cambios. Superficies pleurales y pericardio sin alteraciones. Grandes vasos mediastínicos permeables y de calibre normal. Corazón de tamaño normal. No se observan adenopatías mediastínicas ni hiliares. Esqueleto torácico sin lesiones agresivas.
Impresión: Estudio torácico sin evidencia de diseminación de primario conocido.